Informe de TC de tórax
Hallazgos: Árbol traqueo- bronquial permeable. Distorsión de arquitectura pulmonar, con disminución de volumen del pulmón derecho, que se asocia a bronquiectasias varicosas y quísticas del lóbulo superior derecho, opacidades pleuropulmonares retráctiles y del segmento superior del lóbulo inferior derecho, de aspecto secuelar. Algunos nódulos calcificados bilaterales. Resolución prácticamente completa del vidrio esmerilado bilateral descrito en examen previo, así como disminución del engrosamiento parietal bronquial. Difusos nódulos centrolobulillares pequeños, que predominan en lóbulo inferior derecho y exhiben morfología de "arbol en brote". No se observa focos de condensación. Tenue patrón de atenuación en mosaico en los lóbulos superiores, con menor calibre de los vasos en las áreas hipodensas, posiblemente por bronquiolitis constrictiva. No se identifica derrame pleural. Pericardio sin alteraciones. Corazón de tamaño normal. Arteria pulmonar dilatada de 34 mm, resto de grandes vasos mediastínicos de calibre conservado. Placas calcificadas en arterias coronarias. No se observa linfonodos mediastínicos aumentados de tamaño. Esqueleto torácico sin lesiones de aspecto infiltrativo. Catéter yugular derecho con extremo en vena cava superior. Destaca aumento difuso de la densidad hepática hasta 70 UH en promedio, mientras que en examen previo su densidad era alrededor de 40 UH.
Impresión diagnóstica: Significativa disminución del compromiso pulmonar en vidrio esmerilado bilateral. Hiperdensidad difusa del parénquima hepático, de reciente aparición, considerar trastorno por depósito en relación a fármacos.